TC de tórax
Descripción de hallazgos: Examen técnicamente limitado por artefactos de movimiento respiratorio. Árbol traqueo-bronquial principal permeable. Pulmones poco insuflados. Con áreas de panalización periférica en ambos campos pulmonares, que poseen gradiente ápico basal. Engrosamiento de septos interlobulillares en ambos ápices. Áreas de vidrio esmerilado en el segmento basal anterior de lóbulo inferior y en segmento posterior del lóbulo superior derecho, otras áreas de estas mismas características se identifican en el segmento apicoposterior del lóbulo superior y en los segmentos basales del lóbulo inferior izquierdo. Bronquiectasias por tracción de predominio de ambas bases pulmonares No se observa derrame pleural ni pericárdico. Corazón de tamaño levemente aumentado. Grandes vasos mediastínicos de trayecto y calibre normales. Aorta con algunas placas de ateroma marginales. No se observan linfonodos mediastínicos aumentados de tamaño. Acuñamiento de los cuerpos vertebrales de T6 y T12 de aspecto antiguo. Espondilosis multisegmentaria. Quiste renal izquierdo de 42 mm de diámetro
Impresión diagnóstica: Enfermedad pulmonar difusa con patrón UIP. Los focos de vidrio esmerilado podrían ser secundarios a hipo insuflación sin poder descartar origen inflamatorio - Infeccioso o congestión pulmonar. Cardiomegalia. Ateromatosis aórtica marginal. Fracturas osteoporóticas de los cuerpos vertebrales de T6 y T12, de aspecto antiguo. Espondilosis dorsal multisegmentaria. Quiste renal izquierdo.